TC DE TÓRAX
HALLAZGOS: Árbol traqueo-bronquial principal permeable. Atelectasias lineales y pequeños nódulos calcificados apicales bilaterales, de aspecto cicatricial. No se observa imágenes de condensación. No se observa nódulos sospechosos. Superficies pleurales y pericardio sin alteraciones. Corazón de tamaño normal. Grandes vasos mediastínicos de trayecto y calibre normales. Leve ateromatosis parietal de aorta descendente. No se observa linfonodos mediastínicos aumentados de tamaño. Linfonodos hiliares bilaterales levemente aumentados de tamaño hasta 10 mm. Linfonodo hiliar derecho calcificado. Esqueleto torácico sin lesiones traumáticas ni infiltrativas evidentes. Espondilosis dorsal.
IMPRESIÓN: Pequeños linfonodos hiliares levemente aumentados de tamaño, inespecíficos.